HALLAZGOS: Examen técnicamente adecuado, con buena opacificación de la arteria pulmonar y sus ramas. No se observan defectos de llene en el árbol arterial pulmonar compatibles con trombos. Tronco de la arteria pulmonar de 23 mm de diámetro. Cardiomegalia global, con relación VD/VI < 1. Grandes vasos mediastínicos sin alteraciones. Placas de ateroma parcialmente calcificado del arco aórtico. Marcapasos pectoral izquierdo, con dos electrodos continuos con extremo distal en la aurícula derecha y en el VD. No se observan linfonodos mediastínicos aumentados de tamaño. Moderado derrame pleural derecho, con al menos cuatro imágenes nodulares captantes de contraste a derecha, la mayor tamaño mide 25 x 13 mm en el aspecto basal posterior. Pericardio sin alteraciones. Árbol traqueo-bronquial principal permeable. No se identifica imágenes de condensación. Tenues opacidades en vidrio esmerilado difusas bilaterales, con patrón en mosaico y leve engrosamiento intersticial. Bandas atelectásicas en el segmento anterior del lóbulo superior izquierdo, en el segmento medial del lóbulo medio, segmento basal medial y posterior del lóbulo inferior derecho y en el segmento superior y basal posterior del lóbulo inferior izquierdo. Hipercifosis dorsal. Espondilosis dorsal.
IMPRESIÓN: Estudio sin evidencia tromboembolismo pulmonar. Nódulos pleurales derechos de aspecto neoplásico. Cardiomegalia global con signos de congestión pulmonar. Bandas atelectásicas bilaterales.